Hallazgos: Árbol traqueo-bronquial principal permeable. En la cara posterior del tercio superior de la tráquea se observa un pequeño traqueocele. Sin imágenes de condensación. No se observan nódulos mayores a 4 mm. Atelectasia subsegmentaria en el segmento basal posterior del LII. No se observa derrame pleural ni neumotórax. Superficies pleurales sin alteraciones. Corazón de tamaño normal. Grandes vasos mediastínicos de trayecto y calibre normales. Ateromatosis en arco aórtico. No se observan calcificaciones en la aorta ascendente. Calcificaciones en arterias coronarias. Nódulo de mediastino anterior por delante de la aorta ascendente, de 22 mm de diámetro, de contorno bien definido y con densidad de liquido. Se asocia una pequeña imagen nodular adyacente de 5 mm. No se observan linfonodos mediastínicos ni hiliares mayores a 10 mm Esqueleto torácico sin lesiones traumáticas ni infiltrativas evidentes.
Impresión: Ateromatosis aorto-coronario Lesión quística de mediastino anterior que puede corresponder a un quiste tímico. La pequeña imagen nodular adyacente puede corresponder a un linfonodo o ser parte de la lesión. Se sugiere resecar o controlar.